TC DE TÓRAX

HALLAZGOS:
Árbol tráqueo-bronquial principal permeable. Grandes vasos mediastínicos de trayecto y calibre normal. Aorta ascendente de 36 mm, descendente de 29 mm y tronco de arteria pulmonar de 30mm. Pulmones bien insuflados, sin imágenes de condensación ni nódulos. Bandas atelectásicas bibasales. No se observa derrame pleural. No se observa linfonodos mediastínicos aumentados de tamaño. Corazón de tamaño normal. Contorno nodular del lobulo tiroideo izquierdo.

IMPRESIÓN:
Atelectasias bibasales.